TOMOGRAFÍA COMPUTADA DE TÓRAX

DESCRIPCIÓN DE HALLAZGOS:
Árbol traqueobronquial principal permeable. Engrosamiento difuso de las paredes bronquiales. No se observa imágenes categóricas de condensación ni nódulos mayores de 4 mm. Leve derrame pleural bilateral mayor izquierda se atelectasia pasiva parcial de los segmentos basales de lóbulos inferiores mayor izquierda. Corazón de tamaño normal. Imagen de densidad hemática paracardíaca derecha, que no realza ante la administración del medio de contraste, mide 43 x 27 x 36 mm con un volumen aproximado de 21 cc. Compatible con pequeño hematoma, sin evidencia de sangrado activo. Mínimo derrame pericárdico. Extensa ateromatosis calcificada de arterias coronarias y sus ramas. Se identifica revascularización arteria descendente anterior por bypass de arteria mamaria izquierda. Calcificación leve de la válvula aórtica. Tronco de la arteria pulmonar aumentado de calibre, mide 31 mm, similar a estudio previo. Resto de grandes vasos mediastínicos de calibre y trayecto conservado. Placas calcificadas parietales en aorta y vasos supraaórticos, sin cambios. No se observa linfonodos mediastínicos aumentados de tamaño. No se aprecia lesiones óseas destructivas en esqueleto torácico. Mínimo neumomediastino, aumento de la densidad del tejido adiposo adyacente a la esternotomía. No se aprecia colecciones adyacentes al esternón. Amarres metálicos de esternotomía, continuos, no se observa osteólisis.

IMPRESIÓN:
Pequeño hematoma paracardíaco derecho. Cambios postquirúrgicos de cirugía de revascularización. Neumomediastino postquirúrgico. Signos de hipertensión pulmonar. Extensa ateromatosis de vasos coronarios. Ateromatosis aórtica y de vasos supraórticos. Atelectasia del LII y derrame pleural bilateral leve.